Informe de TC de tórax

Hallazgos:
Control Ca vesicular. Se compara con examen 10-03-2017. HALLAZGOS: Árbol traqueo-bronquial principal permeable. Pulmones sin imágenes de condensación ni nódulos sospechosos. Banda atelectásica lingular inferior, sin cambios. Superficies pleurales sin alteraciones. Corazón de tamaño normal. No se observa linfonodos mediastínicos aumentados de tamaño. No se evidencian cambios en la imagen nodular de densidad líquida en el mediastino anterior, mide 18 x 17 x 32 mm. Esqueleto torácico sin lesiones traumáticas ni infiltrativas. Reservorio de quimioterapia pectoral derecho con extremo distal de catéter en aurícula derecha. Hernia diafragmática posterior derecha con contenido adiposo sin cambios.

Impresión:
Lesión quística del mediastino anterior, sin cambios respecto a estudios previos. Leve derrame pericárdico.